Hallazgos: Artefacto de movimiento respiratorio y cardiaco, que degrada la calidad de la imagen. Aorta torácica permeable y de calibre conservado, sin imágenes parietales hiperdensas ni flap de disección. Origen de los troncos supraaórticos, tronco celíaco, arteria mesentérica superior y arterias renales permeables. Tronco de la arteria pulmonar de calibre conservado. No se observa defectos de llene sugerentes de trombos en las ramas arterias pulmonares principales. Corazón globalmente aumentado de tamaño. Leve derrame pericárdico. Algunos linfonodos mediastínicos de hasta 11 mm en la región paratraqueal inferior derecha. Vía aérea principal permeable. Condensación y atelectasia parcial de los lóbulos inferiores, mayor a derecha y del lóbulo medio. Leve derrame pleural derecho con densidad líquido y derrame laminar a izquierda. No se observa neumotórax. Material lineal hiperdenso en el lóbulo inferior derecho.
Impresión: Condensación y atelectasia parcial de lóbulos inferiores y lóbulo medio. Linfonodos mediastínicos levemente aumentados de tamaño. Derrame pleural bilateral mayor a derecha. Cardiomegalia.